Informe de TC de tórax
Hallazgos: Árbol traqueo-bronquial principal permeable. No se observa imágenes de condensación ni nódulos mayores de 5 mm. Disminución de volumen del LM asociado a atelectasias subsegmentarias y retracción pleural. Atelectasias subsegmentarias bibasales y lingulares asociadas a elevación del hemidiafragma izquierdo. Defecto diafragmático anterior, con anillo de 7 mm con asa de colon del ángulo esplénico ascendido al tórax, que presenta leve engrosamiento parietal y aumento de atenuación de tejido adiposo adyacente por su borde antimesentérico. Sin dilatación patológica de asas. Superficies pleurales y pericardio sin alteraciones. Corazón de tamaño normal. No se observa linfonodos mediastínicos aumentados de tamaño. Secuelas de fractura del segundo arco costal anterior derecho y en séptimo y décimo arcos posteriores izquierdos. Resto de esqueleto torácico sin lesiones traumáticas ni infiltrativas evidentes. Múltiples imágenes de densidad metálica (balas) en las partes blandas de la región cervical inferior derecha, región pectoral izquierda, pulmonar apical derecha y región paravertebral izquierda a nivel de octavo cuerpo vertebral. Otras pequeñas imágenes de densidad metálica a nivel de pared costal izquierda, bazo y retroperitoneo. Cálculos calcificados en ambos senos renales hasta 3 mm, no obstructivos.
Impresión: Hernia diafragmática anterior izquierda complicada, con cambios de aspecto isquémico - inflamatorio del ángulo esplénico del colon ascendido del tórax, según lo descrito (hernia de Richter).